TC DE TÓRAX
HALLAZGOS: Traquea y bronquios principales permeables. Fractura del aspecto posterior - lateral de septimo y octavo arcos costales derechos, asociado a neumotórax de leve cuantía . Opacidad en vidrio esmerilado bibasal mayor a derecha sugerente de hipo ventilación o pequeño foco de contusión pulmonar. Campos pulmonares bien expandidos . No hay signos de enfermedad de vía aérea pequeña. Corazón de tamaño normal. No hay derrame pericardio .
IMPRESIÓN: Fracturas costales derecha. Neumotórax derecho de leve cuantía . Áreas en vidrio esmerilado bibasales que pueden ser hipoventilatorias o Pequeños Focos de contusión pulmonar en base derecha.